Tomografía computada de tórax

Descripción de hallazgos:
Neumonectomía izquierda. No se observan signos sugerentes de recidiva a nivel del muñón. Espacio postneumonectomía con contenido líquido, de paredes gruesas, con componente nodular de 26 mm de espesor en el tercio superior y pared posterior. Moderado enfisema centro lobulillar en el pulmón derecho. No se identifican nódulos pulmonares sospechosos. Estructuras mediastínicas desviadas hacia la izquierda. No se observa linfonodos mediastínicos aumentados de tamaño. Pericardio fino. Catéter de quimioterapia con su extremo distal insinuándose en vena cava inferior.

Impresión:
Control CA pulmonar operado. Engrosamiento parietal nodular en el espacio postneumectomía izquierdo, lo que puede representar recidiva. Enfisema moderado en pulmón derecho.